Descripción de hallazgos: Árbol traqueo-bronquial principal permeable. No se observan imágenes de condensación. Se identifican 3 nódulos en el lóbulo superior derecho, el mayor de ellos de 7 mm en el segmento apical (imagen 57) y un nódulo de 5 mm en el segmento superior del lóbulo inferior derecho. Cambios cicatriciales en el segmento posteriore del LSD con enfisema paracicatricial asociado. Superficies pleurales y pericardio sin alteraciones. Corazón de tamaño normal. Grandes vasos mediastínicos de trayecto y calibre normales. No se observan linfonodos mediastínicos aumentados de tamaño. Esqueleto torácico sin lesiones traumáticas ni infiltrativas evidentes. Pequeña hernia diafragmática posterior derecha, con contenido adiposo.
Impresión diagnóstica: Pequeños nódulos pulmonares derechos, de naturaleza indeterminada. Leves cambios cicatriciales en el LSD.